Tomografía computada de tórax
Hallazgos: Árbol traqueo-bronquial principal permeable. No se observa imágenes de condensación. Aumento significativo del tamaño del nódulo pulmonar sólido subpleural superior derecho, que actualmente mide 20 mm (antes 7 mm). Pequeño nódulo pulmonar en el segmento apicoposterior de lóbulo superior izquierdo de 4 mm, que no ha varíado significativamente de tamaño. No han aparecido otros nódulos sospechosos. Finas bandas atelectásicas bibasales. No se observa derrame pleural. Leve derrame pericárdico, de similar cuantía. Corazón de tamaño normal. Grandes vasos mediastínicos de calibre y trayecto conservados. Tenues placas ateromatosas hipodensas aórticas, parcialmente calcificadas. Dos adenopatías paratraqueales inferiores de hasta 11mm. No se observan otros linfonodos mediastínicos mayores de 10 mm. Esqueleto torácico sin lesiones de aspecto destructivo infiltrativo evidentes. No se observan lesiones óseas infiltrativas ni destructivas. Tiroides aumentada de tamaño, con nódulos en lóbulo tiroideo derecho e istmo. Reservorio de quimioterapia en región pectoral derecha con extremo distal del catéter en vena cava superior.
Impresión: Significativo aumento del tamaño del nódulo pulmonar solido del lóbulo superior derecho, en contexto de progresión de su enfermedad de base. Adenopatías mediastínicas. Bocio nodular. Resto del estudio sin cambios significativos.